Informe de TC de tórax

Hallazgos:
Artefacto por movimiento respiratorio y adquisición en espiración, que disminuye la calidad de imagen. Defecto de llene central y dilatación de rama de la arteria pulmonar para el segmento medial del lóbulo medio, compatible con trombo. Arteria pulmonar de calibre normal, mide 26 mm. Aorta torácica permeable de calibre normal, con algunas placas de ateroma parcialmente calcificadas parietales. No se observa flap de disección ni hematoma intramural. Corazón con adelgazamiento de la pared apical del VI. Relación VD/VI menor de 1. Calcificación del anillo mitral y en el plano valvular aórtico. No se observa derrame pericárdico. Escaso derrame pleural bilateral, mayor a derecha. No se identifica adenopatías. Ascenso del hemidiafragma derecho. Catéter venoso yugular derecho con extremo distal insinuado en aurícula derecha. Contenido levemente hiperdenso no vascularizado mal delimitado perivascular a nivel de la porción cervical baja de la vena yugular interna derecha y de la confluencia yugulo subclavia derecha, con extensión al mediastino superior derecho, por sobre nivel del cayado de la vena ácigos, con escasas burbujas de gas, con un espesor máximo de 16 mm. Vasos subclavios derechos y vena yugular interna derecha permeables. No se observa signos de sangrado activo. Tráquea y bronquios principales permeables. Atelectasia de segmentos basales de los lóbulos inferiores. Bandas fibroretráctiles en lóbulos superiores, mayor a derecha de aspecto cicatricial. No se observa focos de condensación ni nódulos pulmonares de morfología sospechosa. No se identifica lesiones óseas destructivas. Prótesis discal intervertebral de columna cervical. Glándula tiroides heterogénea y aumentada de tamaño. Signos de edema del tejido adiposo subcutáneo de la pared toracoabdominal. Líquido peritoneal y signos de daño hepático crónico asociado hipertensión portal, ya conocidos.

Impresión:
Pequeño hematoma de partes blandas perivascular yugular interno y en mediastino superior derecho, posiblemente secundario a punción, sin evidencias de sangrado activo. Tromboembolismo pulmonar de aspecto agudo segmentario del lóbulo medio, sin signos de sobrecarga ventricular derecha. Leve derrame pleural bilateral, mayor a derecha. Ateromatosis cálcica aórtica. Bocio.